Tomografía computada de tórax
Descripción de hallazgos: Árbol traqueobronquial principal permeable. Aorta y arteria pulmonar de trayecto y calibre normal, con algunas placas ateromatosas calcificadas en aorta. Trombosis del tronco venoso braquiocefalico izquierdo. El medio de contraste llega a vena cava superior a través de colaterales del sistema venoso acigos. Lesión en lóbulo superior derecho, parte del segmento medial del lóbulo medio y segmento superior del lóbulo inferior, sin cambios significativos respecto a examen previo.. El nódulo del segmento apicoposterior del lóbulo superior izquierdo ha disminuido de tamaño; actualmente mide 19 mm (media 23 mm). El nódulo pleural previamente descrito en el segmento superior del lóbulo inferior izquierdo ha desaparecido, Enfisema paraseptal y centro acinar bilateral, de predominio en los lóbulos superiores. Ha aparecido leve derrame pleural izquierdo. Linfonodos mediastínicos estables. Corazón de tamaño normal, con derrame pericárdico de leve a mayor cuantía que en examen anterior. Catéter de reservorio y quimioterapia con extremo distal en vena cava superior y trombo no obstructivo distal peri catéter.
Impresión: Lesión del lóbulo superior derecho, sin cambios significativos respecto a examen previo. Lesion nodular, pulmonar izquierda de menor tamaño que en examen previo. Desaparición del nódulo pleural izquierdo Leve derrame pericárdico y pleural izquierdo..